Informe de TC de tórax

Hallazgos:
Examen técnicamente adecuado, con buena opacificación de la arteria pulmonar y sus ramas. No se observan defectos de llene en el árbol arterial pulmonar compatibles con trombos. Tronco de la arteria pulmonar de 23 mm de diámetro. Cámaras cardiacas de tamaño conservado, con relación VD/VI < 1. Grandes vasos mediastínicos sin alteraciones. Ateromatosis mixta en aorta. Adenopatía subcarinal de 11 mm. Superficies pleurales y pericardio sin alteraciones. Árbol traqueo-bronquial principal permeable. Focos de condensación extensos asociado a áreas de vidrio esmerilado en todos los segmentos basales del lóbulo inferior derecho y en segmentos basales posteriores y superior del lóbulo inferior izquierdo. Además se identifican focos de vidrio esmerilado con algunas áreas de relleno alveolar en lóbulos superiores y lóbulo medio de ubicación periférica. Engrosamiento pleural apical bilateral. Esqueleto torácico sin lesiones. Espondilosis.

Impresión diagnóstica:
Examen sin evidencias de tromboembolismo pulmonar. Los hallazgos descritos son altamente sugerentes de neumonía por covid-19. Engrosamiento pleural apical bilateral. Adenopatía subcarinal. Ateromatosis aórtica.